Tomografía computada de tórax
Hallazgos: Aorta torácica permeable y de calibre normal. No se observa hematomas murales, engrosamientos parietales ni flap de disección. Troncos supraaórticos permeables y de calibre normal. Tronco arterial pulmonar de calibre normal, sin trombos en sus ramas principales. Corazón de tamaño conservado. No se observa derrame pericárdico. Linfonodos mediastínicos de tamaño normal. No se observa derrame pleural. Vía aérea principal permeable. No se observa focos de condensación ni nódulos pulmonares sospechosos. Bandas atelectásicas bibasales. Esqueleto torácico sin lesiones destructivas.
Impresión: Sin hallazgos patológicos.